Tomografía computada de tórax

Hallazgos:
Arbol tráqueo bronquial principal permeable. Ha disminuido la atenuación en vidrio esmerilado que comprometía ambos pulmones. Bandas atelectásicas en língula y lóbulos inferiores. Pleura y pericardio sin alteraciones. Corazón de tamaño conservado. Grandes vasos mediastínicos de trayecto conservado. El tronco de la arteria pulmonar mide 35 mm. y la aorta ascendente mide 35 mm. Adenopatía subcarinal derecha de 12 mm. Algunos linfonodos mediastinicos calcificados. Vía venosa subclavia derecha con su extremo distal a nivel de la aurícula ipsilateral. Banda gástrica ajustable a nivel del fondo gástrico, sin signos de complicación aparente.

Impresión:
Remisión parcial del patrón de atenuación en vidrio esmerilado pulmonar. Dilatación del tronco la arteria pulmonar.